Tomografía computada de tórax

Descripción de hallazgos:
Árbol traqueo-bronquial principal permeable. Secreciones traqueales no obstructivas que se movilizan con la tos. No se observan imágenes de condensación ni nódulos. Atelectasias basales posteriores bilaterales. Granulomas calcificados bilaterales, el mayor de ellos en el LSI. Superficies pleurales y pericardio sin alteraciones. Corazón de tamaño normal. Grandes vasos mediastínicos de calibre y trayecto conservado. Tronco de arteria pulmonar mide 29 mm. No se observan adenopatías mediastínicas mayores a 10 mm. Hernia hiatal por deslizamiento de similar magnitud. Nódulos tiroideos sin cambios. Pequeñas hernias diafragmáticas posteriores con contenido adiposo. Quistes hepáticos de los segmentos IVA y VI de aspecto simple, sin cambios

Impresión:
Examen sin evidencias de diseminación del primario conocido.